Tomografía computada de tórax

Descripción de hallazgos:
Árbol traqueo-bronquial principal permeable. Persisten los signos de enfermedad pulmonar intersticial fibrosa caracterizado por opacidades lineales e interfases irregulares de predominio cortical y periférico, asociado a bronquiectasias por tracción. Persiste también un patrón en mosaico bilateral que se acentúa en los cortes en espiración. .Al comparar con estudio previo ha aumentado levemente el reticulado. No se identifica panalización. No se observan nódulos sospechosos ni focos de condensación. No se observa derrame pleural ni pericárdico. Corazón de tamaño normal. Grandes vasos mediastínicos de trayecto y calibre normal . Placas calcificadas en las paredes aorticas. No se observa linfonodos mediastínicos aumentados de tamaño. Esqueleto torácico sin lesiones traumáticas ni infiltrativas evidentes.

Impresión:
Enfermedad pulmonar difusa con elementos de fibrosis, y signos de leve progresión al comparar con examen previo. Su patrón radiológico plantea el diagnóstico diferencial con neumonitis por hipersensibilidad crónica.